Hallazgos: Árbol traqueobronquial principal permeable. Pequeños traqueoceles posterolaterales derechos. Escasas secreciones traqueales superiores. No se observan focos de condensación. Nódulo sólido de 6 mm (imagen 74), uno de 3 mm (imagen 79) y otro subsólido de 4 mm (imagen 105) en segmento apicoposterior izquierdo. Nódulo sólido de 6 mm en el segmento anterior (imagen 140) y otro de 4 mm en segmento apical (imagen 121) del LSD. Nódulo paracisural derecho de 5 mm de morfología poligonal (imagen 145) y otro subpleural anteromedial del LII (imagen 317) sugerentes de linfonodos intrapulmonares. Engrosamiento pleuro-apical bilateral con algunas calcificaciones gruesas a derecha, de aspecto residual. Tenues opacidades e vidrio esmerilado subpleurales en LM. Superficies pleurales y pericardio sin alteraciones. Corazón de tamaño normal. Grandes vasos mediastínicos de trayecto y calibre conservado. Pequeñas placas de ateroma predominantemente blandas en aorta descendente. No se observan linfonodos mediastínicos ni hiliares aumentados de tamaño. Esqueleto torácico sin lesiones de aspecto agresivo.
Impresión: Pequeños nódulos pulmonares bilaterales de naturaleza indeterminada. Se sugieren controlar. Tenues opacidades en vidrio esmerilado aisladas en lóbulo medio, posiblemente en contexto inflamatorio-infeccioso. Ateromatosis aórtica.